Informe de TC de tórax
Descripción de hallazgos: Árbol traqueo bronquial principal permeable. No se observan focos de condensación ni nódulos pulmonares de aspecto sospecho. Enfisema centrolobulillar y paraseptal de predominio de ambos lóbulos superiores, sin cambios. Patrón reticular fino, periférico con predominio de lóbulos inferiores, sin cambios significativos respecto a estudio previo. No se observa derrame pleural. Pericardio sin alteraciones. Corazón de tamaño normal. Ateromatosis cálcica de arterias coronarias. Grandes vasos mediastínicos de calibre y trayecto normales. Reservorio de quimioterapia, ubicado en la región pectoral derecha, con catéter venoso central subclavio derecho, con extremo distal en vena cava superior. No se observan linfonodos mediastínicos aumentados de tamaño. Esqueleto torácico sin lesiones óseas traumáticas ni destructivas. Leve dilatación esofágica con abundante contenido líquido.
Impresión: Estudio sin evidencias de diseminación intra-torácica de primario conocido. Enfisema pulmonar. Mínimos elementos de fibrosis de predominio en lóbulos inferiores, sin cambios significaivos. Ateromatosis cálcica de arterias coronarias.